INFORME DE TC DE TÓRAX

HALLAZGOS:
Catéter venoso central con extremo distal en vena cava superior. Sonda enteral con extremo distal en estómago. Árbol tráqueo-bronquial principal permeable. Tubo endotraqueal con extremo distal a 5 cms de la carina. Grandes vasos mediastínicos de trayecto y calibre normal. Variante anatómica de la arteria subclavia derecha, con origen a nivel del cayado aórtico con trayecto a derecha retroesofáfico. Pulmones poco insuflados. Opacidades en vidrio esmerilado bilateral predominantemente en los lóbulos superiores y lóbulo medio, asociado a engrosamiento septal periférico. Focos de condensación bibasales, predominantemente centrales. Leve enfisema paraseptal. Nódulo pulmonar de 6 mm, en el segmento superior del lóbulo inferior derecho. Leve a moderado derrame pleural bilateral, mayor a derecha. Aumento del número de los linfonodos mediastínicos, de tamaño conservado. Corazón de tamaño levemente aumentado

IMPRESIÓN DIAGNÓSTICA:
Los hallazgos descritos impresionan en el contexto de edema pulmonar, sin poder descartar un foco infeccioso de base. Leve a moderado derrame pulmonar bilateral, mayor a derecha. Nódulo pulmonar del segmento superior del lóbulo inferior derecho, de características indeterminadas. Leve enfisema paraseptal. Arteria subclavia derecha aberrante.